Hallazgos: Árbol traqueobronquial principal permeable. Se observan al menos 10 nódulos pulmonares sólidos de distribución aleatoria, presentes en todos los lóbulos, los de mayor tamaño se ubican en segmento anteromedial del LII (imagen 288) de 7 mm y en segmento medial del LM (imagen 226) de 6 mm. Leve engrosamiento pleuroparenquimatoso apical y en el aspecto posterior de ambos lóbulos superiores, asociado a tenue retículo y a algunas bronquielectasias en segmento apical del LSD. Moderado enfisema paraseptal con bulas de hasta 33 mm. No se observan focos de condensación. Superficies pleurales sin alteraciones. Leve dilatación de cámaras cardíacas izquierdas. Pericardio fino. Grandes vasos mediastínicos de trayecto y calibre normal. Mínima ateromatosis aórtica. No se observan linfonodos mediastínicos, hiliares ni axilares aumentados de tamaño. Tiroides de tamaño normal con nódulos hipodensos a derecha de hasta 12 mm. Reservorio de quimioterapia en el espesor del celular subcutáneo de la región pectoral derecha con extremo distal del catéter en unión cavo-atrial. Esqueleto torácico sin lesiones de aspecto agresivo.
Impresión: Nódulos pulmonares sólidos bilaterales compatibles con metástasis. Moderado enfisema pulmonar. Leve dilatación de cámaras cardíacas izquierdas. Discreta ateromatosis aórtica. Nódulos tiroideos.